TOMOGRAFÍA COMPUTADA DE TÓRAX
HALLAZGOS: Tráquea y bronquios principales permeables. Tubo traqueal con extremo distal a 30 mm de la carina. Secreciones en la tráquea distal y bronquio fuente derecho, así como en los bronquios subsegmentarios basales posterior y lateral del lóbulo inferior izquierdo. Focos de condensación y vidrio esmerilado en las áreas posteriores de los lóbulos inferiores y en el segmento posterior del lóbulo superior derecho, asociados a algunas densidades centrolobulillares en vidrio esmerilado en los lóbulos superiores y lóbulo medio, mayores a izquierda. Enfisema pulmonar paraseptal leve. Derrame pleural leve bilateral, mayor a derecha. No se identifica derrame pericárdico. Corazón aumentado de tamaño, a expensas de las cavidades izquierdas. Calcificaciones coronarias, stent en arteria DA. Tronco pulmonar dilatado, mide 32 mm. Aorta de calibre conservado, cCalcificación severa del plano valvular aórtico. Ateromatosis cálcica aórtica y de vasos supraaórticos. Catéter venoso central yugular derecho con extremo distal en vena cava superior e izquierdo insinuado en vena innominada. Linfonodos mediastínicos de hasta 10 mm. No se observan lesiones óseas traumáticas ni infiltrativas. Nódulo renal exofítico izquierdo de 25 mm. Cálculos calcificados en el seno renal izquierdo.
IMPRESIÓN: Foco de condensación y vidrio esmerilado asociados a densidades centrolobulillares bilaterales, de aspecto inflamatorio-infeccioso. Leve derrame pleural bilateral. Cardiomegalia y signos de valvulopatía aórtica. Dilatación del tronco pulmonar. Ateromatosis aortocoronaria y de vasos supraaórticos. Enfisema pulmonar.